DESCRIPCIÓN DE HALLAZGOS:
Árbol tráqueo-bronquial principal permeable. Grandes vasos mediastínicos de trayecto y calibre normal en este estudio sin contraste. Pulmones poco insuflados, sin imágenes de condensación ni nódulos. Opacidades en banda de aspecto atelectásico en campo pulmonar derecho. No se observa derrame pleural. No se observa linfonodos mediastínicos aumentados de tamaño. Corazón de tamaño normal. Ascenso del hemidiafragma derecho.

IMPRESIÓN:
Examen sin hallazgos patológicos.